TOMOGRAFÍA COMPUTADA DE TÓRAX

DESCRIPCIÓN DE HALLAZGOS:
Adecuado contraste de arteria pulmonar y ramas segmentarias. No se observan defectos de llene sugerentes de trombos. Arteria pulmonar a nivel de la bifurcación de calibre normal. Cámaras cardiacas de tamaño normal, sin desviación de septo y con relación VD/VI menor a 1. Aorta de calibre normal, con calcificaciones parietales en el arco. No se observa linfonodos mediastínicos aumentados de tamaño. Árbol tráqueo-bronquial principal permeable. Como variante anatómica se observa bronquio traqueal derecho para el segmento apical del lóbulo superior derecho. Opacidad en vidrio esmerilado en la periferia del segmento anterior del lóbulo superior izquierdo. Pequeño foco de relleno alveolar periférico en segmento basal lateral del lóbulo inferior derecho. Bandas atelectásicas bibasales. Derrame pleural laminar a derecha. No se observa neumotórax. Fracturas de arcos posteriores costales izquierdos de aspecto antiguo.. Dos sondas enterales con extremo en unión gastroesofágica y avanzado a abdomen.

IMPRESIÓN:
Examen sin evidencias de tromboembolismo pulmonar. Opacidad en vidrio esmerliado en el lóbulo superior izquierdo, inespecífica, que pudiera ser de naturaleza inflamatoria. Pequeño foco de relleno alveolar basal y derrame pleural laminar a derecha. Ateromatosis cálcica aórtica.